Hallazgos: Árbol traqueo-bronquial principal permeable. No se observa foco de condensación ni nódulos pulmonares. Bandas atelectásicas subsegmentarias en lóbulo medio y língula. No se observa derrame pleural ni pericárdico. Corazón de tamaño normal. Grandes vasos mediastínicos de calibre normal. No se observan linfonodos mediastínicos mayores de 10 mm. Esqueleto torácico sin lesiones óseas destructivas.
Impresión diagnóstica: Examen sin evidencia de diseminación torácica.